Tomografía computada de tórax

Hallazgos:
Examen técnicamente adecuado con buena opacificación de la arteria pulmonar, del arco aórtico y de sus ramas principales. No se observan defectos de llene en el árbol arterial pulmonar compatibles con trombos. El tronco de la arteria pulmonar mide 23mm. Cámaras cardíacas de tamaño conservado. Cambios post quirúrgicos consistentes en reemplazo de aorta ascendente con prótesis de 5cm de longitud, bien ubicada, sin defecto de llene ni extravasaciones del medio de contraste. Ya no se observa el aneurisma sacular mutilobulado visto en examen anterior. Leve cantidad de líquido y burbujas de gas adyacente al lecho operatorio, observándose dos tubos de drenaje ubicados en pericardio. Ateromatosis calcificada de aorta torácica. Ha disminuido el derrame pericárdico. No se observan linfonodos mediastínicos mayores de 10 mm Mínimo derrame pleural y neumotórax bilateral con tubos de drenaje pleural bien posicionados a ambos lados. Catéter venoso central con extremo distal en aurícula derecha. Árbol traqueobronquial principal permeable. Han disminuido las imágenes nodulares centrolobulillares y lesiones en árbol en brote ubicadas principalmente en ambos lóbulos superiores. Leve enfisema paraseptal y centrolobulillar de predominio en lóbulos superiores, sin cambios.

Impresión diagnóstica:
Cambios post quirúrgicos de reemplazo protésico de aorta ascendente, sin signos de complicación. Disminución del derrame pericárdico y de las lesiones parenquimatosas pulmonares, respecto a examen previo. Mínimo neumotórax y derrame pleural bilateral. Resto del examen sin cambios significativos que consignar.